TOMOGRAFÍA COMPUTADA DE TÓRAX

HALLAZGOS:
Arteria pulmonar y sus ramas lobares y segmentarias permeables, de calibre y trayecto conservados, sin imágenes intraluminales sugerentes de trombos. Aorta de trayecto y calibre normales Cavidades cardíacas de características habituales. No observo linfonodos mediastinicos aumentados de tamaño. Tráquea y bronquios principales permeables. Parénquima pulmonar de adecuada transparencia Escaso derrame pleural bilateral. Condensación posterior leve bilateral asociada al derrame

IMPRESIÓN:
Examen sin signos actuales de TEP hasta ramas segmentarias. Derrame pleural bilateral leve.